Informe de TC de tórax

Hallazgos:
Árbol tráqueo bronquial principal permeable. Nódulo pulmonar de 4 mm en el segmento anterior del lóbulo superior derecho (imagen 32), de menor tamaño que examen previo, ya no presenta halo en vidrio esmerilado. No hay lesiones pulmonares nuevas ni área de consolidación. No se observa derrame pleural. Adenopatía hiliar derecha de 22 x 16 mm, de menor tamaño que en examen previo. Corazón de tamaño normal. Grandes vasos mediastínicos de calibre y trayecto normales. No se observan lesiones óseas torácicas destructivas. Nódulo tiroideo derecho de 12 mm, sin cambios en comparación a examen previo. Lesión focal hepática hipodensa, sin cambios en comparación a examen previo.

Impresión:
Nódulo pulmonar y adenopatía hiliar derecha que han disminuido significativamente de tamaño en comparación a examen previo.